Hallazgos:
Árbol traqueo-bronquial principal permeable. Traqueocele posterolateral derecho. No se observa imágenes de condensación ni nódulos pulmonares sospechosos. Superficies pleurales y pericardio sin alteraciones. Corazón de tamaño normal. Grandes vasos mediastínicos de calibre conservados. No se observan adenopatías mediastínicas, hiliares ni axilares. Caja torácica con deformidad en pectus excavatum, lo que dado el índice de Haller de 4,8, medido a nivel del la unión corpoxifoidea. Tilt esternal de 12,4°, con inclinación hacia la izquierda. No se observa lesiones óseas traumáticas ni infiltrativas evidentes.

Impresión diagnóstica:
Sa